INFORME DE TC DE TÓRAX

HALLAZGOS:
Vía aérea principal permeable. Nódulo sólido de 6 mm en el segmento basal posterior del LII (imagen 223) no presenta cambios respecto al estudio previo. Nódulo poligonal lingular (imagen 192) de tamaño y apariencia radiológica estable. Aparición de nodulillos centrolobulillares agrupados en el segmento superior del LID y en segmento basal posterior del LII. No se observan focos de condensación. Mínimo enfisema paraseptal en el LSD sin cambios. No se observa derrame pleural. Corazón de tamaño normal, sin derrame pericárdico. Grandes vasos mediastínicos de trayecto calibre normales. Ateromatosis coronaria. No se observan linfonodos mediastínicos de más de 10 mm. Cambios postquirúrgicos de esófago - entero anastomosis. Sin lesiones óseas de aspecto agresivo.

IMPRESIÓN:
Aparición de nodulillos centrolobulillares en el LID y LII sugerentes de bronquiolitis . Nódulo pulmonar en el LII sin cambios respecto estudio previo. Resto del estudio sin cambios significativos.